Informe de TC de tórax
Hallazgos: Árbol traqueo-bronquial principal permeable. Con escasas secreciones en la tráquea. Pulmones sin imágenes de condensación ni nódulos sospechosos. Superficies pleurales y pericardio sin alteraciones. Corazón de tamaño normal. Calcificaciones coronarias. Grandes vasos mediastínicos de trayecto y calibre normales. Algunas placas ateromatosas calcificadas aórticas y de vasos supraaórticos. No se observan linfonodos mediastínicos aumentados de tamaño. Cambios degenerativos en cuerpos vertebrales dorsales inferiores.
Impresión: Leve ateromatosis aórtica y coronaria.